TC de tórax

Hallazgos:
Cánula de traqueostomía. Bien posicionada. Pulmones adecuadamente insuflados, atelectasia cicatricial parcial, retráctil, del LSI asociada a bronquiectasias por tracción, de aspecto residual. Enfisema pulmonar leve, de distribución preferente centrolobulillar y predominio en lóbulos superiores. Aorta torácica y arteria pulmonar de calibre normales. No se demostró ganglios mayores de 10 mm en el mediastino. Las superficies pleurales y pericardio sin alteraciones significativas a consignar. En cuanto a la estructura ósea, está no presenta lesiones de tipo destructivas.

Impresión:
Cicatriz parenquimatosa del LSI. Enfisema pulmonar, de carácter leve.